Informe de TC de tórax

Hallazgos:
Examen técnicamente adecuado, con buena opacificación de la arteria pulmonar y sus ramas. No se observan defectos de llene en el árbol arterial pulmonar compatibles con trombos. Tronco de la arteria pulmonar de 28 mm de diámetro. Corazón de tamaño normal, con relación VD/VI menor a 1. Pericardio sin alteraciones. Aorta de trayecto elongado y tortuoso, de calibre conservado, mide 39 mm en la porción ascendente. Placas ateromatosas calcificadas en aorta y vasos supraaórticos. Árbol traqueo-bronquial principal permeable. No se observan focos de condensación ni nódulos sospechosos. Bandas atelectásicas en la base izquierda. No se observa derrame pleural. No se identifican adenopatías mediastínicas. Esqueleto torácico sin evidencia de lesiones traumáticas ni destructivas, con cambios degenerativos multisegmentarios.

Impresión:
Examen sin evidencias de tromboembolismo pulmonar.